Tomografía computada de tórax
Antecedentes clínicos: Derrame pleural derecho y baja de peso en estudio. Insuficiencia cardiaca.
Hallazgos: Árbol traqueo bronquial principal permeable. Extenso derrame pleural derecho y mínimo derrame pleural izquierdo, no organizados. Engrosamiento pleural derecho contorno liso. Atelectasia parcial del lóbulos medio superior derecho y casi completa del lóbulo inferior derecho asociado al derrame, con broncograma aéreo. Granuloma calcificado en el lóbulo medio y el lóbulo superior izquierdo. No se observan focos de condensación ni nódulos sospechosos. Corazón aumentado de tamaño. Pericardio sin alteraciones. Grandes vasos mediastinicos de calibre y trayecto normales. No se observa linfonodos mediastinicos aumentados de tamaño. Calcificaciones parietales aorticas. Esqueleto torácico sin lesiones traumáticas ni infiltrativas evidentes. Espondilosis dorsal y calcificación del ligamento longitudinal anterior. Marcapasos en región superior izquierda del tórax, cables continuos y electrodos en aurícula y ventrículo derecho.
Impresión diagnóstica: Derrame pleural derecho moderado a severo . ¿Neoplásico? Atelectasias parcial pulmonar derecha, asociado al derrame. Cardiomegalia.